Hallazgos:
Árbol traqueo-bronquial principal permeable. No se observa imágenes de condensación ni nódulos pulmonares sospechosos. Superficies pleurales y pericardio sin alteraciones. No se observa linfonodos mediastínicos ni hiliares aumentados de tamaño. Corazón de tamaño normal. Grandes vasos mediastínicos de trayecto y calibre normales. Leve espondilosis dorsal. Esqueleto torácico sin lesiones de aspecto agresivo.

Impresión:
Examen sin evidencia de diseminación secundaria.